Informe de TC de tórax

Hallazgos:
Árbol traqueo-bronquial principal permeable. El nódulo del LSD ha aumentado su componente cavitado y se identifica mayor tamaño, actualmente mide 32 x 33 mm en sus diámetros transverso y anteroposterior respectivamente (en el estudio previo media 22 x 21 los mismos diámetros), además , sus paredes se encuentran engrosadas con superficie de aspecto nodular. Pequeño nódulo de 2 mm en segmento apicoposterior del lóbulo superior izquierdo sin cambios en comparación con el estudio previo (imagen 75). Pérdida de la arquitectura pulmonar de predominio en lóbulo superior derecho con pérdida de volumen, retículo, bronquiectasias y bronquioloectasias por tracción, ya presentes en el estudio previo, sin variaciones significativas. Superficies pleurales y pericardio sin alteraciones. Corazón de tamaño normal. Grandes vasos mediastínicos de calibre y trayecto conservado. Ateromatosis parcialmente calcificada del arco aórtico y del origen de los vasos supraaórticos. No identifico linfonodos mediastínicos aumentados de tamaño. Esqueleto torácico sin lesiones óseas traumáticas ni destructivas. Reservorio de quimioterapia yugular izquierdo con extremo distal en la vena subclavia izquierda. Signos de mastectomía derecha. Calcificaciones en la mama a izquierda sin cambios significativos.

Impresión:
Nódulo pulmonar superior derecho de mayor tamaño, sin embargo predominantemente excavado en este control. Cambios fibróticos post radiación, estables. Ateromatosis del arco aórtico.